TC de tórax

Descripción de hallazgos:
Árbol tráqueo-bronquial principal permeable. Grandes vasos mediastínicos de trayecto y calibre normal, permeables. Pulmones bien insuflados, sin sombras de condensación Nódulo de 3 mm. en segmento anterior del LSD. Nodulo de 3,6 mm. en segmento superior del LID. No se observa derrame pleural. No se observa linfonodos mediastínicos aumentados de tamaño. Corazón de tamaño normal.

Impresión diagnóstica:
Diminutos nodulos pulmonares, probablemente de naturaleza benigna.